Informe de TC de tórax
Hallazgos: Árbol traqueo-bronquial principal permeable, con grandes bronquiectasias quísticas y varicosas en el lóbulo superior derecho, que en el segmento posterior constituyen una cavidad tabicada de aproximadamente 9 x 5 cm, de pared fina, actualmente sin contenido endoluminal. Las otras bronquiectasias descritas presentan contenido endoluminal. Estas bronquiectasias sólo correspondían a algunas bronquiectasias cilíndricas y quísticas pequeñas en 2017. Foco de condensación en el segmento medial del lóbulo medio, con ocupación distal por secreciones de la vía aérea. Densidades centrolobulillares en vidrio esmerilado en el lóbulo inferior derecho, algunas confluentes. Otras densidades peribroncovasculares en vidrio esmerilado en el lóbulo inferior izquierdo. Nódulos pulmonares sólidos en el segmento apicoposterior del lóbulo superior izquierdo de hasta 5 mm, sin cambios. No se observa derrame pleural ni pericárdico. Corazón de tamaño normal. Grandes vasos mediastínicos de trayecto conservado. Ateromatosis calcificada aortocoronaria y de vasos supraaórticos. Aorta ascendente mide 39 mm. Linfonodos mediastínicos e hiliares bilaterales calcificados, no se observa adenopatías. Dilatación esofágica, sin cambios significativos respecto estudio previo. Esqueleto torácico sin lesiones infiltrativas.
Impresión: Los hallazgos descritos en el parénquima pulmonar son compatibles con compromiso inflamatorio - infeccioso, considerar entre los diagnósticos diferenciales micobacterias. Bronquiectasias del lóbulo superior derecho. Ateromatosis aortocoronaria y de vasos supraaórticos. Dilatación esofágica, sin cambios.